INFORME DE TC DE TÓRAX
HALLAZGOS: Árbol traqueo bronquial principal permeable. Grandes vasos mediastínicos de trayecto y calibre normal. Pulmones bien insuflados, sin imágenes de condensación ni nódulos. No se observa linfonodos mediastínicos aumentados de tamaño. No se observa derrame pleural ni neumotórax. Corazón de tamaño normal. No se observa derrame pericárdico.
IMPRESIÓN DIAGNÓSTICA: Examen sin hallazgos de significado patológico.